TC de tórax
Descripción de hallazgos: Árbol tráqueo-bronquial principal permeable. Grandes vasos mediastínicos de trayecto y calibre normal. No se observa linfonodos mediastínicos aumentados de tamaño. Pulmones bien insuflados, sin imágenes de condensación. Enfisema centrolobulillar y paraseptal leve. Nódulo ovalado de bordes regulares de 6mm en el segmento lateral del lóbulo medio, de carácter indeterminado. No se observa derrame pleural. Corazón de tamaño normal.
Impresión: Nódulo pulmonar derecho de naturaleza indeterminada. Enfisema pulmonar.